INFORME DE TC DE TÓRAX

HALLAZGOS:
Árbol traqueo-bronquial principal permeable. Patrón reticular bilateral asociado a bronquiectasias y bronquioloectasias por tracción y áreas de vidrio esmerilado de predominio de segmentos inferiores y periférico, sin panalización. Ascenso del hemidiafragma izquierdo. No se observa focos de condensación ni nódulos de morfología sospechosa. No se observa derrame pleural. Corazón de tamaño normal. Ateromatosis aórtica y de vasos supraórticos. Grandes vasos mediastínicos de trayecto y calibre normales. El tronco de la arteria pulmonar mide 26 mm. Linfonodos mediastínicos paratraqueal inferior derecho y subaórtico aumentados de tamaño hasta 15 mm. Esqueleto torácico sin lesiones. Nódulos hipodensos tiroideos bilaterales, el mayor a izquierda de aproximadamente 19 mm. Hallazgos: Los hallazgos pulmonares descritos son compatibles con enfermedad pulmonar difusa fibrosante, con patrón probable UIP. Adenopatías mediastínicas. Nódulos tiroideos.